Informe de TC de tórax
Hallazgos: Estudio nódulo cavitado pulmonar, búsqueda de espondilodiscitis versus abscesos cerebrales. Hallazgos. Examen limitado por artefacto de movimiento respiratorio. Vía aérea principal permeable. Tubo traqueal en posición baja, insinuado en bronquio fuente derecho. Atelectasia completa del lóbulo inferior izquierdo y parcial del lóbulo inferior derecho. Múltiples nódulos pulmonares bilaterales de márgenes mal definidos, todos periféricos, algunas confluentes y varios cavitados, los mayores de 30 mm en el segmento anterior del lóbulo superior derecho y dos contiguos que en conjunto miden 43 mm en el segmento lateral del lóbulo medio. Líquido pleural laminar bilateral. Grandes vasos mediastínicos permeables. Dilatación del tronco de la arteria pulmonar, mide 36 mm. Placas de ateroma calcificadas parietales aórticas. Corazón aumentado tamaño en forma difusa. Leve derrame pericárdico. Linfonodos mediastínicos levemente aumentados de tamaño hasta 12 mm a nivel paratraqueal inferior derecho. Catéter central yugular derecho con extremo distal en vena cava superior. Leve aumento de volumen y densidad las partes blandas de la región cervical inferior derecha, de aspecto inflamatorio ¿post punción? La sinovial de la articulación glenohumeral derecha está distendida, con realce periférico y algunas colecciones que se extienden a la región subescapular, la mayor de 31 mm, asociado a aspecto edematoso de los músculos y el tejido adiposo subcutáneo de la cintura escapular de este lado. No se observa lesiones óseas de aspecto agresivo. Sonda enteral avanzada a estómago. Glándula tiroides aumentada de tamaño, con varios nódulos hipodensos bilaterales.
Impresión: Nódulos y masas pulmonares bilaterales, algunas cavitadas, de aspecto inflamatorio - infeccioso. Por sus características considerar embolia séptica. Hallazgos compatibles con sinovitis glenohumeral derecha, posiblemente en contexto de artritis séptica. Signos de hipertensión pulmonar. Cardiomegalia. Atelectasia de lóbulos inferiores. Líquido pleural laminar bilateral y leve derrame pericárdico. Bocio nodular. Tubo traqueal en posición baja.